Informe de TC de tórax
Hallazgos: Aorta torácica permeable de calibre normal. No se observa flap de disección, hematoma intramural ni cambios inflamatorios periaórticos. Algunas placas de ateroma hipodensas parietales aórticas. Orígenes de los troncos supraaórticos permeables y de calibre normal. Tronco de la arteria pulmonar de calibre normal, no se observa trombos en sus ramas principales. Corazón de tamaño normal. No se observa derrame pericárdico. Derrame pleural laminar izquierdo. Atelectasias bibasales. Tiroides aumentada de tamaño, especialmente el lóbulo izquierdo. Linfonodos paraaórtico izquierdo de 9 mm, inespecífico. No se observa otras adenopatías mediastínicas ni hiliares. Reservorio de quimioterapia subcutáneo pectoral izquierdo con extremo distal de catéter en vena braquiocefálica izquierda. Catéter central yugular derecho con extremo distal en vena cava superior. Vía aérea principal permeable. Engrosamiento difuso de las paredes bronquiales. No se observa focos de condensación. Mínimo engrosamiento septal liso de los lóbulos superiores. No se observa nódulos de carácter sospechoso. Esqueleto torácico sin lesiones destructivas.
Impresión diagnóstica: Bocio difuso. Derrame pleural izquierdo laminar. Ateromatosis aórtica. Pequeña adenopatía paraaórtica izquierda, inespecífica.